TC de tórax
Hallazgos: No se identifica una imagen sugerente de trombos a nivel principal ni segmentario. El tronco de la arteria pulmonar mide hasta 28 mm. Corazón levemente aumentado de tamaño, con relación ventrículo derecho-ventrículo izquierdo menor a uno. Engrosamiento de la válvula aórtica y calcificación. Leve derrame pericárdico laminar. La aorta ascendente mide 41 mm y la descendente 24 mm. Arbol traqueobronquial principal permeable. Ascenso diafragmático con atelectasias bibasales. Pulmones bien insuflados. Leve engrosamiento de la cisura menor. Linfonodos prevasculares que miden hasta 6 mm de diámetro menor. No identifico adenopatías hiliares ni mediastínicas. No se observa derrame pleural. Engrosamiento concéntrico del esófago. Esqueleto torácico de aspecto conservado.
Impresión: Examen sin hallazgos sugerentes de tromboembolismo pulmonar. Leve cardiomegalia. Valvulopatía aórtica. Leve derrame pericárdico. Atelectasias bibasales. Engrosamiento inespecífico de la pared del esófago torácico.